Hallazgos: Árbol traqueobronquial principal permeable. Pequeño traqueocele posterolateral derecho. No se observan focos de condensación. No hay derrame pleural ni neumotórax. Grandes vasos mediastínicos de trayecto y calibre conservados. No se observan linfonodos mediastínicos aumentados de tamaño. Corazón de tamaño normal. No se observa derrame pericárdico. Esqueleto torácico sin alteraciones.
Impresión: Examen sin evidencias de diseminación intratorácica.